Tomografía computada de tórax

Hallazgos:
Vía aérea principal permeable. No se observan imágenes de condensación. Enfisema centrolobulillar y paraseptal bilateral. Persisten los dos nódulos de 4 mm en el lóbulo inferior derecho, sin cambios. No se observa derrame pleural. Grandes vasos mediastínicos permeables. Placas de ateroma parietales aórticas parcialmente calcificadas. El tronco de la arteria pulmonar mide aproximadamente 36 mm. Corazón de tamaño normal. Calcificaciones en arterias coronarias. Linfonodos mediastínicos paratraqueales superiores e inferiores derechos sin variaciones. Linfonodo hiliar izquierdo de 10 mm, sin variaciones significativas. La adenopatía subcarinal ha aumentado de tamaño, actualmente 23 mm , así como algunos linfonodos retrocrurales derechos que actualmente miden 7 mm (previamente 4 mm). Adenopatía hiliar derecha por delante de la vena pulmonar inferior que mide 20 mm vs 8 mm en estudio previo. Imágenes escleróticas óseas, sin cambios, ha aumentado el componente de partes blandas en torno a la lesión de T11, el que se insinúa al canal raquídeo. Reservorio de quimioterapia en pared torácica anterior derecha con un catéter con extremo en vena cava superior.

Impresión:
Nódulos pulmonares izquierdos, de naturaleza indeterminada, estables. Aumento de tamaño de adenopatía subcarinal y de linfonodos retrocrurales y en hilio pulmonar derechos. Aumento de calibre de la arteria pulmonar. Lesiones óseas escleróticas, algunas con mayor componente de partes blandas. Enfisema pulmonar. Ateromatosis cálcica aórtica y de arterias coronarias. INFORME PACIENTE PROTOCOLO SEGÚN RECIST LESIONES TARGET Nº Órgano Subsitio Medidas (mm) 1 mediastino subcarinal 23 Sumatoria Total 23 LESIONES NO TARGET Nº Órgano Subsitio 1 mediastino paratraqueal Presente Ä 2 pulmon LII Presente Ä 3 huesos multifocal Presente Ä LESIONES NUEVAS Nº Órgano Subsitio Medidas (mm) 1 mediastino retrocrural 7 2 Hilio derecho Anterior a vena pulmonar inferior 20